INFORME DE TC DE TÓRAX
HALLAZGOS: Vía aérea principal permeable. No se observa focos de condensación ni nódulos pulmonares sospechosos. Pequeño nódulo sólido de 3 mm en el segmento apical del lóbulo superior derecho (imagen 106). Bandas atelectásicas basales a derecha. Muy pequeñas imágenes quísticas pulmonares aisladas a derecha, inespecíficas. Líquido pleural laminar a derecha. Grandes vasos mediastínicos permeables y de calibre normal. Corazón de tamaño aumentado, por crecimiento de las cámaras derechas. No se observa derrame pericárdico. Linfonodos mediastínicos e hiliares de tamaño normal. No se observa lesiones óseas destructivas.
IMPRESIÓN: Dilatación de cámaras cardíacas derechas. Pequeño nódulo pulmonar derecho de naturaleza indeterminada.